TC DE TÓRAX

HALLAZGOS:
Árbol traqueobronquial principal permeable. Pulmones adecuadamente insuflados, sin imágenes categóricas de condensación ni nódulos. No se identifica derrame pleural ni neumotórax. El linfonodo paracardiaco derecho identificado en examen previo está levemente disminuido de tamaño, mide actualmente 6 mm en su eje corto. No se identifican otros linfonodos mediastínicos aumentados de tamaño. Corazón de tamaño normal.

IMPRESIÓN:
La adenopatía paracardiaca derecha que ha disminuido de tamaño, actualmente con características de linfonodo de tamaño normal.